HALLAZGOS: Nódulo de 8 mm en el segmento apical del lóbulo superior derecho. Nódulo calcificado en el lóbulo medio. Nódulo de 4 mm en el segmento basal ántero-medial del lóbulo inferior izquierdo. No se observan focos de condensación. Superficies pleurales normales. Grandes vasos de trayecto y calibre conservado. Corazón de tamaño normal. Pericardio sin alteraciones. Linfonodos hiliares y mediastínicos normales. Glándula tiroides aumentada de tamaño en el lóbulo derecho.
IMPRESIÓN DIAGNÓSTICA: Nódulos pulmonares de naturaleza indeterminada. Se sugiere controlar en 6 meses.